Hallazgos:
Examen técnicamente adecuado, con buena opacificación de la arteria pulmonar y sus ramas. No se observan defectos de llene en el árbol arterial pulmonar compatibles con trombos. Cámaras cardiacas de tamaño conservado, con relación VD/VI < 1. Tronco de la arteria pulmonar de 31 mm de diámetro. Resto de grandes vasos mediastínicos de trayecto y calibre conservado. Leve ateromatosis coronaria y del arco aórtico. Superficies pleurales y pericardio sin alteraciones. Adenopatía hiliar derecha. Ganglios mediastínicos de tamaño normal. Árbol traqueo-bronquial principal permeable. No se identifican imágenes de condensación ni nódulos sospechosos. Bandas atelectasias subsegmentarias en todos los lóbulos. Mínimo retículo subpleural en áreas declive, que podría estar en contexto de hipoventilación. Esqueleto torácico sin lesiones óseas de aspecto agresivo.

Impresión:
Examen sin evidencias de tromboembolismo pulmonar. Leve dilatación del tronco de la arteria pulmonar, que podría reflejar hipertensión pulmonar. Leve ateromatosis aortocoronaria. Adenopatía hiliar derecha inespecífica.